TC de tórax

Descripción de hallazgos:
Tráquea y bronquios principales permeables. Bronquiolectasias aisladas en el segmento superior del lóbulo inferior derecho. No se identifica focos de condensación ni nódulos sospechosos. Bandas atelectásicas bibasales. Ya no es visible el nódulo sólido del segmento basal medial del LID descrito previamente. No se observa derrame pleural. Pequeño engrosamiento pleural de 4 mm de espesor en el lóbulo inferior izquierdo. Arteria subclavia derecha aberrante, como variante anatómica, algo dilatada en el segmento proximal, las arterias carótidas comunes nacen de un tronco común. Ateromatosis aórtica, con leve dilatación del arco distal, alcanza 31 mm de diámetro. No se identifica adenopatías hiliares, mediastínicas ni axilares. Linfonodos mediastínicos e hiliares derechos calcificados. Corazón muestra dilatación de la aurícula izquierda y pequeña dilatación sacular septoapical del VI. No se identifica derrame pericárdico. Esqueleto óseo visible muestra marcada osteopenia. Con respecto estudio previo, se ha hecho evidente un acuñamiento del compartimento anterior de la vértebra D12, sugerente de fractura osteoporótica. Persiste la espondilosis multisegmentaria del resto de la columna dorsal. Glándula tiroides heterogénea. Aerobilia de las ramas para el lóbulo izquierdo y los cambios postquirúrgicos hepáticos.

Impresión diagnóstica:
Ateromatosis de la aorta torácica. Dilatación de las cavidades cardíacas izquierdas. Fractura de cuerpo vertebral D12 con morfología en cuña, que sugiere etiología osteoporótica.